Informe de TC de tórax

Hallazgos:
Árbol traqueobronquial principal permeable. Persiste engrosamiento septal difuso asociado a extensas areas en vidrio esmerilado de predominio basal, que comprometen todos los lóbulos pulmonares de similar extensión a estudio previo. Nódulos centrolobulillares bilaterales, de predominio superior derecho. Mínimo enfisema paraseptal. Bandas atelectásicas subsegmentarias basales posteriores bilaterales. Pequeños focos de relleno alveolar nuevos parcheados de predominio en el campo pulmonar derecho. Superficies pleurales y pericardio sin alteraciones. Cardiomegalia marcada, dilatación auricular izquierda. Ateromatosis coronaria. Dilatación y calcificaciones ateromatosas de tronco pulmonar y sus ramas, mide 43 mm de diámetro. Resto de vasos mediastínicos de trayecto y calibre normal. Ateromatosis aortica. Se observan linfonodos paratraqueal superior derecho de 9 mm, paratraqueales inferiores bilaterales de hasta 14 mm, hiliares bilaterales de hasta 10 mm, en cadena mamaria izquierda (2) y derecha (1) de hasta 5 mm. Sin cambios significativos, Esqueleto torácico sin lesiones de aspecto agresivo.

Impresión:
Opacidades pulmonares en vidrio esmerilado, sin cambios con respecto a estudio previo, inespecíficas. Pequeños focos de relleno alveolar nuevos , posiblemente de naturaleza inflamatoria infecciosa. Signos de hipertensión pulmonar crónica severa con ateromatosis del territorio vascular pulmonar.